TOMOGRAFÍA COMPUTADA DE TÓRAX

HALLAZGOS:
El árbol traqueo bronqual principal se observa permeable. En el bronquio fuente izquierdo se observa una imagen con aspecto de acúmulo de secreciones dependiente de la pared anterior. En el bronquio intermedio se observa otra imagen de similares características. Condensación del lóbulo inferior derecho comprometiendo todos los segmentos basales. Condensación del lóbulo inferior izquierdo, comprometiendo el segmento basal posterior y lateral. Derrame pleural de moderada cuantía bilateral. Càmaras cardíacas discretamente aumentadas de tamaño. No se observa linofnodos mediastínicos aumentados de tamaño. Cánula de traqueostomía en posición adecuada. Sonda enteral avanzada hasta abdomen. Línea venosa con su extremo distal en vena cava superior.

IMPRESIÓN DIAGNÓSTICA:
Condensaciones de ambos lóbulos inferiores compatibles con focos neumónicos. Derrame pleural bilateral.